Hallazgos:
Estudio dirigido a la aorta torácica. Válvula aórtica tricúspide de velos finos no calcificados. Los diámetros de la raíz aórtica son: Anillo 26. Senos 27,4. Unión seno tubular 24. Aorta ascendente tubular 26. Arco aórtico de calibre normal, origen conjunto de arteria innominada y la carótida izquierda. Aorta descendente torácica de calibre normal sin alteraciones parietales. Las venas subclavias, porción visible de yugulares internas, troncos venosos y vena cava superior son permeables. Vena cava inferior y aurícula derecha permeables. VD de calibre normal. El tronco y las principales ramas de arteria pulmonar son permeables, no hay imagen de tromboembolismo. Vía aérea principal permeable. No se observan focos de condensación. En segmento basal anteromedial de lóbulo inferior izquierdo se observa nódulo subpleural, de 6 mm de diámetro, posiblemente Linfonodo. Contornos pleurales y pericárdicos sin alteraciones. Corazón de tamaño normal. Grandes vasos mediastínicos de calibre y trayecto conservados. No se observa linfonodos mediastínicos mayores de 10 mm de diámetro. Esqueleto torácico sin lesiones traumáticas ni agresivas.

Impresión:
Estudio sin hallazgos patológicos significativos.